Hallazgos: Tráquea y bronquios principales permeables. Pulmones adecuadamente insuflados. No se observan imágenes de condensación. Nódulo poligonal periférico de 5,5 mm en el lóbulo inferior derecho, con aspecto de linfonodo intrapulmonar. Pequeños nódulos calcificados de hasta 4 mm en lóbulo superior izquierdo, en lóbulo inferior izquierdo y en el lóbulo superior derecho, todos de aspecto benigno. No se observa derrame pleural ni neumotórax. Estenosis y extensas calcificaciones de la válvula aórtica. Aorta ascendente levemente dilatada hasta 41 mm, sin placas de ateromatosis. Algunas placas calcificadas en aorta descendente. Resto de los grandes vasos mediastínicos de calibre y trayecto conservado. Corazón de tamaño conservado. No se identifican linfonodos mediastínicos aumentados de tamaño. Hígado disminuido de tamaño, de contornos nodulares, con densidad conservada, hallazgos sugerentes de daño hepático crónico. No se identifican lesiones focales en este estudio no contrastado. Linfonodos frénicos inferiores de hasta 8 mm. Aumento del número de linfonodos en el ligamento gastrohepático, todos menores de 7 mm. Ateromatosis cálcica de la aorta abdominal.
Impresión: Nódulo poligonal periférico en el lóbulo inferior derecho, con aspecto de linfonodo intrapulmonar. Pequeños nódulos calcificados en LSI, LII y LSD, de aspecto benigno. Estenosis de la válvula aórtica. Leve dilatación de la aorta ascendente. Leve ateromatosis cálcica de la aorta descendente y abdominal. Signos de daño hepático crónico.